Informe de TC de tórax
Hallazgos: Árbol tráqueo-bronquial principal permeable. El bronquio del segmento apical del lobulo superior derecho emerge directamente desde el bronquio fuente derecho (variante anatómica). Grandes vasos mediastínicos de trayecto y calibre normal. Pulmones bien insuflados, sin sombras de condensación ni nódulos. No se observa derrame pleural. No se observa linfonodos mediastínicos aumentados de tamaño. Corazón de tamaño normal.
Impresión: Examen sin hallazgos patológicos.